TC de tórax
Descripción de hallazgos: Árbol traqueo bronquial principal permeable, con secreciones endotraqueales. Engrosamiento de paredes bronquiales difuso, asociado a opacidades centrolobulillares en arbol en brote de distribución difusa. No se observan imágenes de condensación. Nódulo de 5 mm en LII (img 74). No se observan linfonodos mediastínicos aumentados de tamaño. Corazón de tamaño normal. pericardio sin alteraciones. Vasos mediastinicos son de trayecto y calibre normales. Nódulo retrotraqueal derecho en el inlet toracico (img 21) de 13 mm., con densidad espontánea de 90UH. No se observa derrame pleural, placa pleural no calcificada de superficie lisa posterior derecha. Esqueleto torácico sin lesiones destructivas.
Impresión: Compromiso difuso de la via aerea con patron de bronquiolitis hipersecretora. Nodulo retrotraqueal alto denso, plantea un quiste de duplicación vs tejido tiroideo ectópico, eventualmente controlar con estudio contrastado. Placa pleural derecha.